HALLAZGOS:
Árbol traqueo-bronquial principal permeable. Pulmones sin imágenes de condensación. Nódulos pulmonares bilaterales que no han aumentado en número ni en tamaño respecto a examen previo. Superficies pleurales y pericardio sin alteraciones. Corazón de tamaño normal. Grandes vasos mediastínicos de trayecto y calibre normales. Nódulo tiroideo derecho hipodenso, de 3 mm de diámetro. Esqueleto torácico sin lesiones de aspecto agresivo. Imágenes compatibles con hemangioma en vértebras T6 y T10.

IMPRESIÓN:
Nódulos pulmonares bilaterales, de naturaleza indeterminada, sin cambios significativos respecto a estudio previo.